HALLAZGOS: Árbol tráqueo-bronquial principal permeable. Engrosamiento bilateral de las paredes bronquiales y algunos fenómenos de impactación mucosa de la vía aérea periférica. Bronquiectasias cilíndricas en lóbulos inferiores y, en menor medida, en lóbulo medio y língula. No se observan focos de condensación. Opacidades pulmonares bibasales, posiblemente hipoventilatorias. Opacidad nodular subsólida de 6 mm en segmento basal lateral del lóbulo inferior derecho. Imagen quística aislada a nivel de segmento lateral de lóbulo medio de 6 mm. Superficies pleurales sin alteraciones, no se observa derrame pleural. Corazón de tamaño normal. Grandes vasos mediastínicos de calibre y trayecto normales. Calcificaciones parietales de aorta descendente. Como variante anatómica se observa nacimiento común de arteria carótida común izquierda y tronco arterial braquiocefálico. No se observa linfonodos mediastínicos aumentados de tamaño. Esqueleto torácico sin lesiones de aspecto agresivo. Contenido denso y cálculos en el lumen vesicular.
IMPRESIÓN: Bronquiectasias bilaterales. Pequeño nódulo pulmonar subsólido en LID de naturaleza indeterminada. Ateromatosis aórtica. Colelitiasis.